Descripción de hallazgos: Vía aérea principal permeable. Leve dilatación bronquial en el lóbulo medio y lóbulos inferiores. Ha aparecido una opacidad nodular peribronquial en el segmento posterior del lóbulo superior derecho, mide aproximadamente 15 x 21 mm. En el mismo segmento se observan además algunos nodulillos centrolobulillares en vidrio esmerilado rodeando la lesión antes descrita. Persisten sin cambios las tenues opacidades lineales bibasales basales posteriores. No se observa derrame pleural. Corazón de tamaño normal. Pericardio sin alteraciones. Grandes vasos mediastínicos permeables. Persiste leve dilatación de la raíz aórtica y ateromatosis parietal parcialmente calcificada. Aumento de tamaño de algunos linfonodos mediastínicos e hiliares, a modo de ejemplo, un linfonodo paratraqueal superior derecho aumentó de 6 a 9 mm y un linfonodo hiliar izquierdo de 8 a 10 mm. Esqueleto torácico sin evidencia de lesiones traumáticas ni destructivas. Reservorio de quimioterapia en región pectoral derecha con extremo distal en vena cava superior. Pequeña hernia hiatal por deslizamiento.
Impresión diagnóstica: Opacidad nodular peribronquial en el lóbulo superior derecho, que podría ser de origen inflamatorio. Se sugiere controlar en 6-8 semanas. Aumento de tamaño de adenopatías mediastínicas e hiliares. Resto del examen sin cambios significativos.